TC de tórax

Hallazgos:
Pulmones adecuadamente insuflados. Tráquea y bronquios principales permeables, de calibre y trayecto conservado. Los vasos mediastínicos de calibre normal. Ateromatosis cálcica de cayado aórtico, aorta descendente y troncos supraaórticos principales. Corazón de tamaño normal. No se observa derrame pericárdico. Ateromatosis cálcica de arterias coronarias. No se observa derrame pleural ni neumotórax. El nódulo pulmonar adosado a la cisura mayor izquierda, persiste sin variaciones respecto de examen previo. Nódulos calcificados en el segmento superior del lóbulo inferior izquierdo y segmento basal posterior del lóbulo inferior izquierdo, menores de 2 mm.

Impresión diagnóstica:
Nódulos pulmonares a izquierda, de aspecto benigno. Ateromatosis cálcica de aorta y arterias coronarias.